Informe de TC de tórax

Hallazgos:
Tubo traqueal con extremo distal a 1,5 cm de la carina. En el vértice del hemitorax derecho se observa colección extrapleural espontáneamente densa, que mide 57 x 57 x 47 mm., desplazando el parénquima pulmonar adyacente. Bronquio traqueal para el segmento apical del LSD como variante anatómica. Condensación atelectásica de los segmentos apical y posterior del lóbulo superior derecho (secundario a la colección extrapleural antes descrita). Condensación de ambos lóbulos inferiores mayor a derecha Banda atelectásica basal izquierda. No se identifican nódulos. Leve derrame pleural derecho laminar hiperdenso. No se observa linfonodos mediastínicos aumentados de tamaño. Grandes vasos mediastínicos de trayecto y calibre normal. La aorta ascendente mide 25 mm, la descendente mide 24 mm y el tronco de la arteria pulmonar mide 22 mm. Corazón aumentado de tamaño. No se observa derrame pericárdico. Catéter venoso yugular derecho con extremo distal en vena cava superior. Sonda enteral con extremo distal en cavidad gástrica.

Impresión:
Colección apical derecha extrapleural, compatible con hematoma. Condensaciones multifocales compatibles con focos de neumonia. Hemotórax derecho laminar.